TC DE TÓRAX

DESCRIPCIÓN DE HALLAZGOS:
Árbol traqueo-bronquial principal permeable. Focos de condensación y opacidades en vidrio esmerilado distribuidos en forma parcheada, peribroncovascular y en la periferia de los segmentos posteriores de ambos lóbulos inferiores y segmento posterior del LSI, con algunas áreas de distribución perilobulillar. Todas han disminuido de extensión respecto al estudio previo y algunas han desaparecido dejando tenues áreas de vidrio esmerilado. No se observan nuevos focos de consolidación. Moderado enfisema centrolobulillar, acentuado hacia los ápices. Superficies pleurales y pericardio sin alteraciones. Corazón de tamaño normal. Grandes vasos mediastínicos de trayecto y calibre normales. Placas ateromatosas calcificadas en la aorta torácica y abdominal, coronarias y en vasos supra-aórticos. No se observan linfonodos mediastínicos aumentados de tamaño. Esqueleto torácico sin lesiones traumáticas ni infiltrativas evidentes. En imágenes de abdomen superior se observan clips quirúrgicos en lecho vesicular y lesiones exofíticas de aspecto quístico en ambos riñones.

IMPRESIÓN:
Focos de condensación que dadas sus características y evolución son sugerentes de neumonia organizada. Moderado enfisema pulmonar. Ateromatosis aórtica, coronaria y de vasos supra-aórticos.